TC de tórax
Hallazgos: Árbol traqueo-bronquial principal permeable. Nódulo en el segmento anterior del LSD menos definido que en estudio previo tiene un diámetro discretamente mayor. El resto del nódulo no presentan cambios. El nódulo de mayor tamaño, de 8 mm, no presenta variación. No se observa aparición de nuevos nódulos pulmonares. Opacidades reticulares bilaterales, de predominio en segmentos basales pulmonares, asociadas a bronquiolectasias por tracción no presentan cambios significativos. No se observa panal. No se observan imágenes de condensación pulmonar. Dos quistes del espacio aéreo en lóbulo inferior derecho, sin cambios. Superficies pleurales sin alteraciones. Ateromatosis calcificada aórtica, de vasos supraaórticos y arterias coronarias. Aorta y arteria pulmonar de calibre normal. Dilatación leve de arteria bronquial izquierda. Corazón de tamaño normal. Dispositivo de marcapasos en tercio superior de pared torácica izquierda, con extremos distales en aurícula y ventrículo derecho. No se observan linfonodos mediastínicos aumentados de tamaño. Esqueleto torácico sin lesiones traumáticas ni infiltrativas evidentes. Espondilosis dorsal. Reservorio de quimioterapia en tercio superior de pared torácica derecha con extremo distal en vena cava superior. Nódulos tiroideos izquierdos, sin cambios.
Impresión: Nódulos pulmonares sin cambios significativos. Discreta variación de tamaño de un nódulo del lóbulo superior derecho. Enfermedad pulmonar intersticial estable. Ateromatosis aórto-coronaria y de vasos supraaórticos.